Informe de TC de tórax

Descripción de hallazgos:
Artefacto por movimiento. Adecuado contraste de la arteria pulmonar, sin identificarse defectos de llene sugerentes de trombos. Grandes vasos mediastínicos de calibre normal, la arteria pulmonar mide 27 mm. Corazón de tamaño normal. Leve derrame pericárdico. No se identifica adenopatías. No se observa derrame pleural. Sonda enteral avanzada a abdomen. Vía aérea principal permeable. Escasas atelectasias bibasales. No se observa focos de condensación ni nódulos pulmonares sospechosos. Esqueleto torácico sin lesiones destructivas.

Impresión:
Sin evidencias de tromboembolismo pulmonar. Atelectasias bibasales.